Descripción de hallazgos:
Arbol tráqueo bronquial principal permeable. Insuflación pulmonar adecuada. No se observa nódulos pulmonares. Estructuras vasculares y mediastínicas sin alteraciones. Cámaras cardíacas de tamaño normal. No se observa linfonodos mediastínicos aumentados de tamaño. No se observa derrame pleural.

Impresión diagnóstica:
Examen sin hallazgos de lesión diseminación intratorácica de su enfermedad de base.